Hallazgos: Aorta y arteria pulmonar permeable, de calibre normal, se observan algunas placas calcificadas en relación al arco aórtico. Corazón de tamaño normal. Linfonodos de hasta 14 mm en ventana aorto pulmonar pretraqueales, subcarinales, algunos con algunas calcificaciones en su espesor. También se observan adenopatías retrocrurales de hasta 17 mm. Tráquea y bronquios principales permeables. Pulmones bien insuflados. Leve enfisema centroacinoso predominante en lóbulos superiores. Pequeñas bandas atelectásicas subsegmentarias en lóbulo medio y lóbulo superior izquierdo. Pequeños nódulos de 7 mm y 3 mm en el lóbulo medio derecho y de 4 mm en el segmento lateral de la língula. No se observan focos de condensación ni derrame pleural.
Impresión: Adenopatías mediastínicas. Leve ateromatosis cálcica aórtica. Pequeños nódulos pulmonares bilaterales de naturaleza indeterminada. Leve enfisema centroacinoso.